Descripción de hallazgos:
Examen técnicamente adecuado, presenta buena opacificación de la arteria pulmonar y sus ramas. No se observan defectos de llenado endovascular en el árbol arterial pulmonar sugerente de trombo. El tronco de la arteria pulmonar mide 28 mm de diámetro. Relación VD-VI < a 1. Grandes vasos mediastínicos de trayecto y calibre normales. Se observa leve ateromatosis aórtica a nivel de arco y aorta descendente torácica. No se observan linfonodos mediastínicos aumentados de tamaño. Corazón aumentado de tamaño en forma global. Leve cantidad de líquido pericárdico. Leve derrame pleural derecho asociado a escasa cantidad de líquido a nivel de la cisura mayor, con atelectasia pasiva del parénquima pulmonar adyacente en el lóbulo inferior derecho. Vía aérea central permeable. No se observa imágenes de condensación, nódulos, ni neumotórax. Bandas atelectásicas bibasales mas notorias a izquierda. Engrosamiento septal de predominio basal derecho. Leve enfisema centrolobulillar. Incidentalmente, se observa enfisema de las partes blandas paravertebrales derechas y a nivel del canal medular.

Impresión diagnóstica:
Examen sin evidencias de tromboembolismo pulmonar. Atelectasias bibasales. Leve derrame pleural derecho y pericárdico. Cardiomegalia. Ateromatosis aórtica.